TC de tórax
Hallazgos: Troncos supraaórticos de trayecto y calibre habitual, con placas de ateroma parcialmente calcificadas en el origen de tronco braquiocefálico derecho, la AC común y subclavia izquierdas, que determinan estenosis menor a un 60%. Aorta ascendente, arco aórtico y aorta descendente permeables, de calibre conservado, no presenta imágenes espontáneamente hiperdensas que sugieran hematoma intramural ni flap de disección. Placas de ateroma parcialmente calcificadas en todo el trayecto de la aorta, que no determinan estenosis significativas. Algunas de ellas son de aspecto irregular en el tercio medio e inferior de la aorta descendente. El tronco de la arteria pulmonar mide 20 mm diámetro. No se identifica defectos de llene en el árbol arterial pulmonar que sean sugerentes de trombos. Corazón de tamaño normal, sin derrame pericárdico. No se observa linfonodos mediastínicos mayores a 10 mm. Tráquea y bronquios principales permeables. No se observan focos de condensación. Nódulos pulmonares sólidos de 5 y 7 mm en el segmento apical del lóbulo superior derecho (imágenes 81 y 101) Enfisema pulmonar centrilobular moderado y paraseptal leve bilateral. No se observa derrame pleural. Estructura ósea sin lesiones de aspecto agresivo.
Impresión: Enfermedad ateromatosa parcialmente calcificada de vasos supraaórticos y aorta, sin estenosis significativas, con algunas placas de aspecto irregular en la aorta torácica descendente. Nódulos pulmonares sólidos derechos, se sugiere control con Tomografía computada sin contraste en 3-6 meses. Enfisema pulmonar bilateral.